Descripción de hallazgos:
Árbol tráqueo-bronquial permeable. Bronquio traqueal para el segmento apical del lóbulo superior derecho Opacidades lineales e irregulares en la región central del lóbulo superior derecho de aspecto residual, asociado a signos de disminución de volumen, Lobectomía inferior derecha. Los nódulos en vidrio esmerilado del segmento posterior de LSD y apicoposterior del LSI no presentan cambios significativos. Corazón de tamaño normal. Pericardio sin alteraciones. Tronco de la arteria pulmonar aumentado de tamaño, mide 33 mm de diámetro. Aorta de trayecto y calibre normales. Ateromatosis con calcificaciones del arco aórtico y del nacimiento de la arteria subclavia izquierda. Nódulo mediastínico anterior de aspecto quístico, sin cambios respecto a examen previo. No se observa lesiones óseas traumáticas ni destructivas.

Impresión:
Nódulos en vidrio esmerilado estables en tamaño. Lesión de aspecto quístico en mediastino anterior sin variaciones respecto a examen previo. Dilatación de la arteria pulmonar que puede estar en contexto de hipertensión pulmonar. Bronquio traqueal.